Informe de TC de tórax

Hallazgos:
Aorta de trayecto y calibre normal. No se observa imagen sugerente de hematoma intramural o disección clásica. Escasas placas calcificadas en el arco aórtico. Tronco de la arteria pulmonar de calibre normal. No se observa imágenes sugerentes de trombo. Calcificaciones en el territorio de la arteria coronaria. Cámaras cardíacas de tamaño normal.

Impresión diagnóstica:
Examen negativo para disección aórtica. Enfermedad pulmonar difusa con elementos de fibrosis cortical.